INFORME DE TC DE TÓRAX
DESCRIPCIÓN DE HALLAZGOS: Examen técnicamente adecuado, con buena opacificación de la arteria pulmonar y sus ramas. No se observan defectos de llene en el árbol arterial pulmonar compatibles con trombos. Irregularidad en relación de la arteria del segmento anterior del LSD, probablemente secundaria a artefacto de movimiento. Tronco de la arteria pulmonar de 30 mm de diámetro. Severa cardiomegalia. El aumento de tamaño de las cámaras cardiacas tiene una relación VD/VI < 1. Grandes vasos mediastínicos de disposición normal. Placas de ateroma calcificadas en el trayecto aórtico. No se observan linfonodos mediastínicos aumentados de tamaño. Moderado derrame pleural derecho. No se observa derrame pericárdico. Árbol traqueo-bronquial principal permeable. Pulmones hipoinsuflados con importante artefacto de movimiento. Atelectasia pasiva del pulmón derecho. Algunas opacidades aisladas mal definidas, en vidrio esmerilado, en el pulmón izquierdo. Colelitiasis.
IMPRESIÓN: Examen sin evidencias de tromboembolismo pulmonar. Signos de insuficiencia cardiaca congestiva. Moderado derrame pleural derecho Atelectasia pasiva del pulmón derecho. Algunas opacidades aisladas, en vidrio esmerilado, en el pulmón izquierdo. Colelitiasis.